TOMOGRAFÍA COMPUTADA DE TÓRAX
DESCRIPCIÓN DE HALLAZGOS: Tráquea y bronquios principales permeables. En lóbulo inferior izquierdo se observa un gran foco de condensación cavitado, de aproximadamente 6 cm en su eje mayor y con un tenue halo de vidrio esmerilado. También se observa otro pequeño foco de condensación en segmento posterior del lóbulo inferior derecho. En el parénquima adyacente al foco de condensación cavitado se observan nódulos centrolobulillares y algunos focos de vidrio esmerilado bilaterales, que pudiesen corresponder a nuevos focos de condensación iniciales. Engrosamiento septal liso adyacente sugerente de edema. Superficie pleural y pericárdica sin alteraciones. Grandes vasos mediastínicos de grosor y trayecto normales. Corazón de tamaño normal. Ateromatosis cálcica coronaria. No se observan linfonodos mayores de 10 mm. Esqueleto torácico sin evidencias traumáticas ni infiltrativas.
IMPRESIÓN: Focos de consolidación bilaterales, el del lóbulo inferior izquierdo cavitado con alteraciones en parénquima adyacente que sugieren origen inflamatorio- infeccioso. Ateromatosis coronaria.